Informe de TC de tórax

Descripción de hallazgos:
Examen técnicamente adecuado, con buena opacificación de la arteria pulmonar y sus ramas. Defecto de llene en rama subsegmentaria anterior de la arteria pulmonar apico-posterior del lóbulo superior izquierdo compatible con trombo. No se observan otros defectos de llene compatibles con trombos. Tronco de la arteria pulmonar de 25 mm de diámetro. Corazón de tamaño levemente aumentado, con relación VD/VI < 1. Grandes vasos mediastínicos de trayecto y calibre normal. Ateromatosis calcificada aórtica. No se observa linfonodos mediastínicos mayores de 10 mm. Superficies pleurales y pericardio sin alteraciones. Árbol traqueo-bronquial principal permeable. Pulmones bien insuflados, sin imágenes de condensación. Atelectasias subsegmentarias en lóbulos inferiores. Nódulo de 4 mm en segmento apical del LSD (imagen 37) y nódulo de 3 mm en segmento superior del lóbulo inferior izquierdo (imagen 165). No se observa lesiones óseas traumáticas ni destructivas. Aumento tamaño nodular de la tiroides, a expensas de lóbulo derecho. Pequeña hernia hiatal por deslizamiento. Nódulo suprarrenal derecho de 16 mm. Lesión de 5 mm de densidad grasa y calcificación de 3 mm en la cola y cuerpo del páncreas.

Impresión:
Tromboembolismo pulmonar en rama subsegmentaria apicoposterior izquierda sin evidencia de sobrecarga del ventrículo derecho. Ateromatosis aórtica. Bocio. Pequeña hernia hiatal. Nódulo suprarrenal derecho.